Informe de TC de tórax
Hallazgos: Árbol tráqueo-bronquial principal permeable. Pulmones bien insuflados, sin imágenes de condensación Pequeños nódulos de 3 mm y 4 mm en el lóbulo superior derecho y lóbulo medio. Nódulo poligonal de 5 mm en segmento basal lateral del lóbulo inferior izquierdo con aspecto de linfonodo intrapulmonar. Adenopatías hiliares bilaterales de hasta 10 mm. Linfonodos mediastínicos aumentados de tamaño, los más evidentes paraesofágicos inferiores de hasta 8 mm de diámetro. Numerosas adenopatías axilares bilaterales de hasta 14 mm. Grandes vasos mediastínicos de trayecto y calibre normal. Corazón de tamaño normal.
Impresión: Pequeños nódulos pulmonares de naturaleza indeterminada. Adenopatías mediastínicas, hiliares y axilares bilaterales.